TC de tórax

Antecedentes clínicos de aneurisma torácico operado en control. Se dispone de tomografía computada previa del 9 de abril del 2018 para comparar. Hallazgos. Se ha instalado endoprótesis de aorta torácica descendente, anclaje proximal a nivel del origen de arteria subclavia izquierda, sin evidencia de infiltración, anclaje distal a nivel de la vena pulmonares inferiores, coincide con una marcada angulación de la aorta, presenta zona de falta de aposición entre la prótesis y la pared aórtica, que determina una filtración retrograda significativa. Raíz aórtica de morfología tricúspide con diámetros de: Anillo 20 Senos 35 Unión seno tubular 29 Aorta ascendente tubular mide 40 mm El arco aórtico trasverso mide 35 mm En relación a anclaje distal de la prótesis y zona de filtración retrógrada el diámetro la aorta es de 56 mm (en estudio previo era de 58 ). No se han agregado flaps de disección. Aorta torácica descendente persiste con importante elongación y pequeñas placas de ateroma calcificadas en las paredes. Aorta ascendente y cayado aórtico de calibre conservado, sin variación. Tronco vasculares supraaórticos permeables y de calibre normal. Corazón de tamaño normal. Arteria pulmonar de calibre conservado. Múltiples calcificaciones en arterias coronarias, y stent de revascularización en DA. Tráquea y bronquios de calibres normales. No se han agregado áreas de condensación ni lesiones nodulares pulmonares. Persiste atelectasia perianeurismática en lóbulo inferior izquierdo, sin variación. Leve enfisema paraseptal en ambos lóbulos superiores. No se ha agregado derrame pleural. Nódulo tiroideo derecho, sin cambios. Resto sin variación.

Impresión:
Endoprótesis en aorta torácica descendente, con endoleak tipo Ib. Emergencia de troncos vasculares supraaórticos permeables.